Tomografía computada de tórax

Hallazgos:
Árbol traqueo-bronquial principal permeable. No se identifican imágenes de condensación. Pequeño nódulo pulmonar sólido de 5 mm en segmento basal posterior del lóbulo inferior izquierdo. Engrosamiento bronquial difuso y trazas de enfisema centroacinar. Grandes vasos mediastínicos de calibre trayecto normales. Placas ateromatosas parcialmente calcificadas en aorta y troncos vasculares supraaórticos. Superficies pleurales y pericardio sin alteraciones. Corazón de tamaño normal. Tenues calcificaciones en vasos coronarios. No se identifican linfonodos mediastínicos mayores de 10 mm. Esqueleto torácico sin lesiones agresivas evidentes. Cambios degenerativos en columna dorsal.

Impresión:
Mínimo enfisema pulmonar. Pequeño nódulo pulmonar izquierdo, inespecífico. Ateromatosis aortocoronaria y de vasos supraaórticos.